Tomografía computada de tórax
Hallazgos: Masa pulmonar en lóbulo superior izquierdo y que margina el bronquio lobar, de contornos lobulados y espiculados, con broncograma aéreo y que mide aproximadamente 80 x 55mm en sus diámetros axiales principales por 47mm en su eje cefalocaudal. Esta lesión pulmonar hacia lateral contacta ampliamente la superficie pleural no logrando identificar un plano de clivaje graso, hacia medial margina y estenosa levemente el bronquio del lóbulo superior,y ocupa y amputa parte de las estructuras bronquiales para el segmento ápico posterior. Se asocia engrosamiento de los septos adyacentes con presencia de algunos nódulos satélites. Hacia su aspecto más lateral y basal impresiona extenderse hacia el segmento superior del lóbulo inferior izquierdo. Pequeños nódulos pulmonares sólidos de hasta 4 mm en región apical del lóbulo superior izquierdo y otra en segmento anterior del lóbulo superior derecho (imagen 113) Extenso enfisema pulmonar centroacinar con distorsión de la arquitectura pulmonar y moderado paraseptal, que predomina en lóbulos superiores y en segmentos superiores de ambos lóbulos inferiores. Bulas bilaterales, las mayores en el segmento superior del lóbulo inferior derecho de hasta 27 mm. Pequeños nódulos calcificados bilaterales. Adenopatía paratraqueal inferior derecha de 12 mm. No identifico otros linfonodos mayores de 10 mm en este estudio no contrastado. Árbol traqueobronquial principal permeable, con secreciones traqueobronquiales. Corazón de tamaño normal. Calcificaciones coronarias y algunas en el plano de la válvula aórtica. Aorta torácica de calibre conservado y elongada, con placas calcificadas parietales, mayores en el arco y aorta descendente. También se identifican placas calcificadas en vasos supraaórticos. No se observa derrame pleural ni pericárdico. Esqueleto torácico sin lesiones infiltrativas evidentes. Secuelas de fracturas en arcos costales 5º, 6º y 7º izquierdos. Glándula tiroides aumentada de tamaño, con nódulos hipodensos y calcificaciones en lóbulo derecho.
Impresión diagnóstica: Masa pulmonar en lóbulo superior izquierdo con compromiso de las estructuras bronquiales y extensión al lóbulo inferior, que plantea un origen neoplásico como primera posibilidad. Pequeños nódulos pulmonares satélites y otros en lóbulos superiores, de posible origen secundario. Engrosamiento de los septos adyacentes a la lesión principal, posiblemente por congestión linfática o linfangitis carcinomatosa. Adenopatía mediastínica. Enfisema pulmonar destructivo. Artrosis aórtica, coronaria y de vasos supraaórticos. Secuelas de fracturas de arcos costales izquierdos. Bocio nodular.